TOMOGRAFÍA COMPUTADA DE TÓRAX
DESCRIPCIÓN DE HALLAZGOS: Árbol traqueo-bronquial principal permeable. Ascenso diafragmático derecho. No se observan imágenes de condensación. Tenue área de vidrio esmerilado mal definido en el segmento basal medial del lóbulo inferior derecho, posiblemente atelectásica. Superficies pleurales y pericardio sin alteraciones. Corazón de tamaño aumentado, por dilatación acentuada de las cámaras cardíacas derechas. Grandes vasos mediastínicos de tamaño normal. Pequeñas placas ateromatosas cálcicas aisladas en aorta descendente. No se observan linfonodos mediastínicos aumentados de tamaño. Esqueleto torácico sin lesiones.
IMPRESIÓN: Examen sin evidencia de diseminación. Dilatación de cámaras cardíacas derechas.